Tomografía computada de tórax
Descripción de hallazgos: Tráquea y bronquios principales permeables, de calibre normal. Leve engrosamiento difuso y bilateral de las paredes bronquiales, mayor en lóbulos inferiores. Bandas atelectásicas subsegmentarias en lóbulo medio y lóbulos inferiores. Pequeños nódulos sólidos en segmento posterior del lóbulo superior derecho y segmento medial del lóbulo medio de 1 mm (imagen 173 y 215) No se identifica condensación, derrame pleural ni neumotórax. No se observa linfonodos mediastínicos mayores de 10 mm. Corazón de tamaño normal. Engrosamiento pericárdico focal en porción apical e inferomedial, sin derrame pericárdico. Grandes vasos mediastínicos de trayecto y calibre normal. Ateromatosis aórtica. Esqueleto torácico sin lesiones infiltrativas ni traumáticas evidentes. Masa con densidad de partes blandas en el tejido adiposo subcutáneo anterior al músculo dorsal ancho izquierdo, mide 16 x 30 mm en sus diámetros axiales.
Impresión: Hallazgos sugerentes de bronquiolitis. Nódulos pulmonares en LSD y LM inespecíficos. Engrosamiento pericárdico focal. Masa en tejido adiposo subcutáneo de la pared torácica izquierda.